TC de tórax

Descripción de hallazgos:
En comparación a examen previo ha disminuido de tamaño la colección pleural en relación al lóbulo inferior izquierdo que actualmente mide 3.7 x 1.4 cm. en el eje axial, con contenido hidroaéreo y pared que realza, asociado al engrosamiento pleural adyacente, ocupación del espacio aéreo adyacente y finas bandas atelectásicas. No se observan otras alteraciones en el parénquima pulmonar. Tráquea y bronquios principales permeables. Corazón y grandes vasos sin cambios. No se observan adenopatías mediastínicas.